Tomografía computada de tórax

Hallazgos:
Aorta torácica permeable y de calibre normal, no se observa disecciones, hematomas ni cambios inflamatorios perivasculares. Escasas calcificaciones parietales en arco y aorta descendente. No se observan signos de sangrado activo. Troncos supraaórticos permeables y de calibre normal. Tronco de la arteria pulmonar de calibre normal, no se observa trombos en sus ramas principales. Corazón de tamaño normal, no se observa derrame pericárdico.Calcificaciones en arterias coronarias. Algunos linfonodos retrotraqueales, paratraqueales superiores e inferiores derechos e hiliares derechos de hasta 11 mm. Derrame pleural bilateral laminar, mayor a derecha. Sonda enteral avanzada a abdomen. Catéter central periférico derecho con extremo distal en vena cava superior. Cambios quirúrgicos en las partes blandas de la región cervical inferior, no se observa colecciones. Vía aérea principal permeable. Tubo traqueal bien situado. Secreciones en el bronquio fuente derecho. Pequeños focos de relleno alveolar y vidrio esmerilado en los segmentos posterior del lóbulo superior derecho y en la periferia de los segmentos basales de los lóbulos inferiores. No se observa lesiones óseas de carácter agresivo.

Impresión:
Pequeños focos de vidrio esmerilado y de relleno alveolar bilaterales. Ateromatosis aortocoronaria. Derrame pleural bilateral laminar. Pequeñas adenopatías mediastínicas e hiliares derechas.